DESCRIPCIÓN DE HALLAZGOS:
Árbol traqueo-bronquial principal permeable, con leve engrosamiento parietal bronquial difuso y algunas impactaciones mucosas subsegmentarias. Pulmones adecuadamente insuflados, sin imágenes de condensación. Pequeños nódulos sólidos y opacidad nodulares en vidrio esmerilado de hasta 4 mm en el segmento ápico-posterior del LSI, apical del LSD y superior del LII. Leve enfisema paraseptal. Opacidades reticulares subpleurales aisladas en el lóbulo medio, inespecíficas. No se identifica derrame pleural ni neumotórax. Corazón de tamaño normal, sin derrame pericárdico. Calcificaciones coronarias. Grandes vasos mediastínicos permeables y de calibre normal. Origen común de tronco braquiocefálico derecho y carótida izquierda como variante. Escasas placas calcificadas parietales aórticas y de vasos supraaórticos. No se observan linfonodos mediastínicos ni axilares aumentados de tamaño. Esqueleto torácico sin lesiones de aspecto agresivo.

IMPRESIÓN:
Pequeños nódulos pulmonares superiores bilaterales, indeterminados. Signos inflamatorios de la vía aérea. Leve enfisema pulmonar. Ateromatosis aortocoronaria y supraaórtica.